TOMOGRAFÍA COMPUTADA DE TÓRAX

HALLAZGOS:
Árbol traqueo-bronquial principal permeable. Pulmones sin imágenes de condensación ni nódulos mayores de 4 mm. Superficies pleurales y pericardio sin alteraciones. Corazón de tamaño normal. Grandes vasos mediastínicos de calibre y trayecto normal. Leve ateromatosis cálcica coronaria. No se observa linfonodos mayores de 10 mm. Esqueleto torácico sin lesiones traumáticas ni infiltrativas. Leve espondilosis dorsal media. Reservorio de quimioterapia en pared torácica derecha, con extremo distal en vena cava superior.

IMPRESIÓN:
Examen sin hallazgos sugerentes de diseminación torácica. Ateromatosis coronaria.